Informe de TC de tórax
Hallazgos: Árbol traqueo-bronquial principal permeable. No se observan imágenes de condensación ni nódulos mayores de 5 mm. Vidrio esmerilado subpleural en áreas dependientes de los lóbulos inferiores, que puede deberse al decúbito. No se observa derrame pleural o pericárdico ni neumotórax. Corazón de tamaño normal. Grandes vasos mediastínicos de trayecto y calibre normales. No se observan linfonodos mediastínicos aumentados de tamaño. Lesión ósea de borde esclerótico de aspecto no agresivo en el cuerpo vertebral de T12. No se observa lesiones traumáticas evidentes. Pequeña solución de continuidad cutánea asociado a aumento de atenuación del tejido celular subcutáneo de la pared torácica derecha.
Impresión diagnóstica: Pequeño defecto cutáneo de la pared torácica derecha. Resto sin hallazgos significativos.